Tomografía computada de tórax
Hallazgos: Árbol traqueo-bronquial principal permeable. Pulmones sin imágenes de condensación ni nódulos mayores de 5 mm. Superficies pleurales y pericardio sin alteraciones. Corazón de tamaño normal. Grandes vasos mediastínicos de trayecto y calibre normales. No se observa linfonodos mediastínicos aumentados de tamaño. Esqueleto torácico sin lesiones traumáticas ni infiltrativas evidentes. Leve espondilosis dorsal. Aumento difuso de tamaño de la glándula tiroides. Pequeña hernia hiatal por deslizamiento.
Impresión diagnóstica: Examen sin evidencia de diseminación secundaria. Bocio. Pequeña hernia hiatal.